Informe de TC de tórax

Hallazgos:
Flap de disección aortico, que se inicia a nivel desde la arteria subclavia izquierda hasta la arteria iliaca común izquierda., con punto de entrada prácticamente en el origen de la disección. El falso lumen tiene un diámetro maximo de 5 cm a nivel de la aorta descendente proximal y se observa parcialmente trombosado hasta la bifurcación ilíaca. El diámetro del falso lumen prácticamente no presenta variaciones con respecto a tomografia computada previa. Los diámetros mayores de la aorta se observan en aorta descendente proximal donde alcanza 6,4 cm y en la porción infrarenal de la aorta abdominal donde alcanza 5,2 cm. Tronco braquiocefálico y arteria carótida común izquierda de calibre conservado y permeables. Arteria subclavia izquierda con flapp de disección, sin compromiso de la arteria vertebral ipsilateral. El tronco celiaco y arteria mesentérica superior se originan en el lumen verdadero, de adecuado calibre y permeables. La arteria renal derecha se origina en el lumen verdadero, de calibre conservado y permeable. La arteria renal izquierda nace del lumen verdadero, pero se observa comprimida por el falso lumen y presentando un flap de disección que se extiende hasta el hilio. A nivel de la arteria renal izquierda se observa un punto de entrada al falso lumen. La arteria mesentérica inferior se origina en el lumen falso, de calibre conservado, con contrate tardio. La arteria ilíaca derecha con algunas placas de ateromatosis cálcica no obstructivas, de calibre conservado y permeable. Arteria ilíaca común a izquierda con flapp de disección y algunas placas de ateromatosis cálcica no obstructivas. Hígado de forma, tamaño y densidad tomográfica conservada, con realce precoz y homogeneo. El riñón derecho de forma, tamaño y grosor parenquimatoso normal. Presenta adecuada concentración del medio de contraste. El riñón izquierdo presenta adelgazamiento cortical focal , y realce parenquimatoso mas tardío. Colon y asas de intestino delgado de calibre conservado y sin signos de isquemia.

Impresión:
Disección aórtica crónica tipo B con lumen falso parcialmente trombosado, mayor de 4 cm de diámetro, sin crecimiento significativo con respecto a control previo. Obstrucción mecánica parcial de la arteria renal izquierda con hipoperfusión de este riñón. Cicatrices corticales renales izquierdas.